Informe de TC de tórax
Hallazgos: Árbol tráqueo-bronquial principal permeable. Bronquiectasias cilíndricas bilaterales, de predominio en lóbulos superiores. Grandes vasos mediastínicos de trayecto normal. Placas de ateroma parietales aórticas y en troncos supraaórticos. Aorta ascendente mide 34 mm. Tronco de arteria pulmonar mide 27 mm. Dilatación de arterias bronquiales. Atelectasia del segmento medial del lóbulo medio, con bronquiectasias en su interior. Pequeños focos de condensación multifocales bilaterales, algunos de distribución peribroncovascular asociado a opacidades en vidrio esmerilado y densidades nodulares centrolobulillares con morfología de árbol en brote. No se observa derrame pleural. Gran hernia diafragmática central con contenido gástrico y asas intestinales, asociada a atelectasia distal. Linfonodos mediastínicos de hasta 12 mm. Corazón de tamaño conservado. Calcificaciones en arterias coronarias. Lesión hipodensa focal hepática de aproximadamente 42 mm. Vía biliar extrahepática aumentada de calibre hasta 9 mm. Quiste renal izquierdo de 19 mm.
Impresión: Bronquiectasias bilaterales. Focos de condensación y en vidrio esmerilado de aspecto inflamatorio-infeccioso. Hernia posiblemente hiatal con contenido gástrico y asas intestinales. Ateromatosis aórtica, de troncos supraaórticos y de arterias coronarias. Lesión focal hepática de naturaleza indeterminada. Leve dilatación de vía biliar extrahepática. Quiste renal izquierdo.